Hallazgos:
Árbol tráqueo-bronquial principal permeable. Grandes vasos mediastínicos de trayecto y calibre normal. Nódulo de 4 mm en el segmento apical del lóbulo superior derecho. Se mantienen algunas áreas en vidrio esmerilado bilaterales de similares características que en examen anterior. Actualmente se observa un foco de ocupación del espacio aéreo de morfología nodular en el segmento apical del lóbulo inferior derecho de 14 x 6 mm posiblemente un foco inflamatorio. Engrosamiento pleural derecho y suturas derechas. No se observa linfonodos mediastínicos aumentados de tamaño. Corazón de tamaño normal. Calcificaciones parietales de arterias aorta, coronarias y origen de la arteria carótida común derecha. Leve dilatación esofágica en su tercio medio.

Impresión diagnóstica:
Control de neumonitis por hipersensibilidad con similares características al comparar con estudio previo. Nódulo pulmonar derecho de naturaleza indeterminada. Foco de ocupación del espacio aéreo en el lóbulo inferior derecho, posiblemente inflamatorio. Aterosclerosis aórtica y coronaria.